TC DE TÓRAX
HALLAZGOS: Árbol tráqueo-bronquial principal permeable, con algunas secreciones en su lumen. Engrosamiento de las paredes bronquiales en lóbulo medio y segmento superior del LID. Pulmones hipoinsuflados, se observa un gran condensación que compromete casi la totalidad del lóbulo superior derecho asociado a opacidades en vidrio esmerilado y septos engrosados en el segmento anterior, con patrón “crazy paving”, con realce heterogéneo, sin necrosis ni cavitación evidentes. Foco de condensación en el segmento medial del lóbulo medio. Pequeña condensación de segmentos basales a izquierda de aspecto atelectásico. Banda atelectásica basal derecha y opacidades mal delimitadas en el segmento superior del LID. Leve derrame pleural bilateral, mayor a derecha, con derrame cisural derecho, con algunos signos de loculación. Adenopatias hiliares derechas, paratraqueales izquierdas inferiores y subcarinales de hasta 24 mm. Grandes vasos mediastínicos de trayecto y calibre normal. Corazón de tamaño normal. No se observan lesiones óseas destructivas.
IMPRESIÓN DIAGNÓSTICA: Extensa condensación de lóbulo superior derecho, en segmento medial del lóbulo medio y opacidades mal delimitadas en el segmento superior del LSD, de probable etiología inflamatoria-infecciosa, asociado a leve derrame pleural bilateral mayor a derecha, con algunos signos de loculación a derecha. Adenopatías mediastínicas e hiliares derechas, posiblemente reactivas.